Tomografía computada de tórax
Descripción de hallazgos: Vía aérea principal permeable. Tubo traqueal a 34 mm de la carina. Derrame pleural bilateral leve, mayor a izquierda. Atelectasia del lóbulo inferior izquierdo y atelectasias subsegmentarias basales derechas. No se observa neumotórax ni nódulos pulmonares sospechosos. Grandes vasos mediastínicos permeables. Corazón de tamaño normal. No se observa derrame pericárdico. Linfonodos mediastínicos de tamaño normal. Sonda enteral avanzada a abdomen. Cambios de aspecto postquirúrgico en relación al esófago distal. Colección líquida con algunas burbujas de gas mediastínica paraesofágica inferior, descrita tomografías de abdomen previas. Esqueleto torácico sin lesiones destructivas. Catéter central derecho con extremo distal en vena cava superior.
Impresión: Derrame pleural bilateral. Atelectasia lobar inferior izquierda. Colección mediastínica inferior.